Informe de TC de tórax
Descripción de hallazgos: Árbol traqueo-bronquial principal permeable. Bronquiectasias cilíndricas que comprometen principalmente el lóbulo medio y en significativa menor cuantía la língula. Tenues opacidades centrolobulillares en árbol en brote en lóbulo medio y segmento anterior del LID. Nódulo calcificado de 8 mm en el segmento basal posterior izquierdo. No se observan imágenes de condensación ni nódulos sospechosos. Nódulo calcificado en el segmento posterior del LII. Superficies pleurales y pericardio sin alteraciones. Corazón de tamaño normal. Grandes vasos mediastínicos de trayecto y calibre normales. Ateromatosis aórtica y coronaria. No se observan linfonodos mediastínicos aumentados de tamaño. Esqueleto torácico sin lesiones traumáticas ni infiltrativas evidentes.
Impresión: Bronquiectasias en lóbulo medio y língula. Nódulo calcificado de aspecto benigno en el LII. Ateromatosis aórtica y coronaria.